INFORME DE TC DE TÓRAX
DESCRIPCIÓN DE HALLAZGOS: Vía aérea principal permeable, con algunas secreciones en tráquea y bronquio fuente izquierdo. No se observa focos de condensación ni derrame pleural. Pequeño nódulo de 2 mm en el segmento anterior de lóbulo superior derecho (imagen 52) y nódulo poligonal de 4 mm en el segmento lateral del lóbulo medio (imagen 81), sin cambios, de aspecto no agresivo. No se observa nódulos pulmonares mayores de 4 mm. Grandes vasos mediastínicos permeables y de calibre normal. Corazón de tamaño normal. Linfonodos mediastínicos normales. No se observa adenopatías axilares. Prótesis mamaria izquierda. Esqueleto torácico sin lesiones destructivas.
IMPRESIÓN: Sin evidencia de diseminación secundaria.